Informe de TC de tórax

Descripción de hallazgos:
Árbol tráqueo-bronquial principal permeable. Grandes vasos mediastínicos de trayecto normal. Aorta con calcificaciones parietales. Pulmones con atelectasia de ambos lóbulos inferiores, en relación a moderado derrame bilateral, que a derecha exhibe un nódulo de unos 8 mm de espesor, asociado a festoneado de la cortical costal. Adenopatias parataraqueles, subcarinales y paraorticas de hasta 10 mm. Estomago ascendido por via retroesternal, sin alteraciones tomograficas Corazón de tamaño normal. Pericardio sin alteraciones. Múltiples lesiones líticas en cuerpos vertebrales dorsales, la de mayor tamaño en cuerpo de T10.

Impresión diagnóstica:
Derrame bilateral, nódulo de aspecto neoplasico a derecha. Lesiones esqueléticas y adenopatías mediastínicas compatibles con implantes secundarios.